Descripción de hallazgos:
Árbol traqueo-bronquial principal permeable. Extensas áreas de vidrio esmerilado bilaterales que afectan todos los lóbulos pulmonares asociado a condensaciones de predominio peribroncovascular en lóbulos superiores y periféricos en ambos lóbulos inferiores, que afectan entre un 30-40% el parénquima. Superficies pleurales y pericardio sin alteraciones. Corazón de tamaño aumentado. Calcificaciones en porciones proximales de arteria coronaria descendente anterior y circunfleja izquierda. Calcificaciones aórticas, grandes vasos mediastínicos de trayecto y calibre normales. El tronco de la arteria pulmonar mide 31 mm. Linfonodos mediastínicos aumentados levemente de tamaño. Espondilosis dorsal. Fracturas costales derechas de la 2, 3 y 4, con signos de consolidación en evolución. Signos de daño hepático crónico e hipertensión pulmonar.

Impresión diagnóstica:
Focos de condensación y vidrio esmerilado compatibles con neumonía por COVID-19. Cardiomegalia. Ateromatosis aortocoronaria.